Informe de TC de tórax
Hallazgos: Árbol traqueo bronquial principal de calibre conservado y permeable. Bandas atelectásicas planas bibasales. No se observan imágenes de condensación ni masas pulmonares. No hay derrame pleural ni neumotórax. Aorta ascendente alcanza un diámetro máximo de hasta 40 mm, con extensas calcificaciones parietales que comprometen todos sus segmentos y ramas principales, dos pequeñas salientes de perfil aorticas en el arco. Troncos arteriales supraaórticos y tronco de arteria pulmonar de calibre normal. Corazón aumentado de tamaño, sin derrame pericárdico, con calcificaciones a nivel del anillo valvular aórtico, mitrálico y de arterias coronarias. No se identifican adenopatías mediastínicas. En cortes abdominales superiores se observa neumoperitoneo.
Impresión diagnóstica: Neumoperitoneo. Bandas atelectásicas bibasales. Dilatación aórtica asociado a extensa ateromatosis cálcica, que también compromete arterias coronarias y anillo valvular aórtico y mitral. Dos pequeños preudoaneurismas del arco.